TC de tórax
Hallazgos: Árbol tráqueo bronquial principal permeable. No se observa imágenes de condensación. Leve dilatación bronquial y bandas parenquimatosas en la región apical del pulmón izquierdo, posiblemente cambios post actínicos. No han aparecido nódulos pulmonares mayores de 4 mm. Superficies pleurales y pericardio sin alteraciones. Corazón de tamaño normal. Grandes vasos mediastínicos de calibre y trayecto habituales. No se observa linfonodos mayores de 10 mm. Esqueleto torácico sin lesiones infiltrativas.
Impresión: Examen sin evidencias de diseminación torácica de primario conocido.